Informe de TC de tórax
Hallazgos: Vía aérea principal permeable. No se observan imágenes de condensación ni nódulos pulmonares sospechosos. Corazón de tamaño normal. Pericardio sin alteraciones. No se observa derrame pleural. Grandes vasos mediastínicos de calibre y trayecto normales. No se observan adenopatías mediastínicas ni axilares. Esqueleto torácico sin lesiones infiltrativas ni destructivas evidentes.
Impresión: Examen sin hallazgos patológicos.